Informe de TC de tórax

Hallazgos:
Árbol tráqueo-bronquial principal permeable. Grandes vasos mediastínicos de trayecto y calibre normales, con algunas placas de ateroma calcificadas en la aorta. Pulmones bien insuflados, sin imágenes de condensación. Nódulo sólido de margen lobulado de 19 mm en el segmento apical del lóbulo superior derecho. Nódulos de 2 y 3 mm en el segmento apical del lóbulo superior derecho. Nódulo de 2 mm en el segmento posterior del lóbulo superior derecho. Nódulos de hasta 5 mm calcificados a izquierda, benignos. Bandas atelectásicas bibasales y en el segmento superior del lóbulo inferior derecho. No se observa derrame pleural. A nivel cervical, en el espesor de los músculos paraespinales derechos se observa una masa de partes blandas de aspecto neoplásico que realza con el medio de contraste, de contorno parcialmente delimitado, de aproximadamente 71 x 54 mm, que compromete gran parte de la vértebra C7 y, en menor medida, T1, extendiéndose también al canal raquídeo y desplazando hacia anterior las estructuras vasculares. Se asocia a adenopatías cervicales derechas de hasta 13 mm. No se observa linfonodos mediastínicos aumentados de tamaño. Corazón de tamaño normal.

Impresión:
Masa cervical derecha de aspecto neoplásico con destrucción de cuerpos vertebrales e invasión del canal raquídeo Nódulo pulmonar derecho sospechoso de una lesión neoplásica. Adenopatías cervicales. Nódulos pulmonares derechos de naturaleza indeterminada. Ateromatosis cálcica aórtica.